Informe de TC de tórax

Hallazgos:
Tráquea y bronquios permeables, de calibre conservado. Enfisema pulmonar de predominio centrolobulillar mayor la regiones medias y superiores. En el lóbulo superior derecho se observan bandas parenquimatosas, disminución de volumen e imagen de ocupación del espacio aéreo con bronquiectasias en su interior, de aspecto cicatricial. No observo imágenes nodulares sospechosas en su espesor o colecciones. Dilatación bronquial aislada en el lóbulo superior izquierdo. Pequeños foco de vidrio esmerilado en el lóbulo superior e inferior izquierdo. Engrosamiento bronquiolar y pequeños nódulos centrolobulillares en el lóbulo inferior derecho que predominan hacia la segmento basales. Leve engrosamiento septal de predominio basal, mayor cercano a los senos costofrénicos. No se observan focos de condensación parenquimatosa. No se observa derrame pleural. No se identifican nódulos sospechosos. Grandes vasos del mediastino. Aorta torácica de con placas de calcio la pared. Aumento calibre del tronco de la arteria pulmonar mide 34 mm. Corazón aumentado de tamaño. Linfonodos mediastínicos paratraqueales levemente aumentados de tamaño. No observo evidentes adenopatías hiliares. Catéter venoso con extremo en vena cava superior. No se identifican lesiones óseas.

Impresión diagnóstica:
Enfisema pulmonar. Cambios residuales y cicatriciales en el lóbulo superior derecho, que impresionan ser secundarios a un proceso infeccioso previo. Signos de bronquiolitis infecciosa en el lóbulo inferior derecho. Cardiomegalia. Aumento calibre del tronco de la arteria pulmonar. Signos de edema intersticial.